Informe de TC de tórax
Descripción de hallazgos: Arbol traqueobronquial principal permeable. No se observan nódulos sólidos mayores a 3 mm ni condensaciones. Superficies pleurales y pericárdica sin alteraciones. No se observa derrame pleural. Aorta y arteraia pulmonar de calibre y trayecto normales. Escasa representación de venas yugular interna, subclavia y braquiocefálica a izquierda, en relación con catéter reservorio izquierdo cuyo extremo se ubica en la vena innominada. No se observan linfonodos mediastínicos mayores a 10 mm y los linfonodos paratraqueal superior derecho y prevascular previamente descritos han disminuido levemente de tamaño. Corazón de tamaño normal. No se observan lesiones óseas sospechosas.
Impresión diagnóstica: Sin evidencias de diseminación torácica. Signos de trombosis venosa crónica yugular interna, subclavia y braquicefálica izquierdas.